DESCRIPCIÓN DE HALLAZGOS:
No se observan defectos de llene en el árbol arterial pulmonar compatibles con trombos. Tronco de la arteria pulmonar de 24 mm de diámetro. Aumento de tamaño del ventrículo izquierdo, con relación VD/VI < 1. Grandes vasos mediastínicos sin alteraciones. Linfonodos subcarinales aumentados de tamaño de hasta 11mm de diámetro menor. Superficies pleurales y pericardio sin alteraciones. Árbol traqueo-bronquial principal permeable. No se observan imágenes de condensación ni nódulos mayores de 4mm. Bandas atelectásicas subsegmentarias bibasales. Esqueleto torácico sin lesiones traumáticas ni infiltrativas evidentes. Glándula tiroides aumentada de tamaño.

IMPRESIÓN DIAGNÓSTICA:
Examen sin evidencias de tromboembolismo pulmonar. Aumento de tamaño del ventrículo izquierdo. Linfonodos subcarinales aumentados de tamaño. Bandas atelectásicas subsegmentarias bibasales. Bocio difuso.